TC de tórax

Hallazgos:
Árbol tráqueo-bronquial principal permeable. Grandes vasos mediastínicos de trayecto y calibre normal. Pulmones bien insuflados, sin sombras de condensación. Se mantienen de similar tamaño nódulos de los segmentos apical y anterior de LSD, y el nódulo del segmento del LII descritos en estudio previo. No se observa derrame pleural. Nódulo de 2 mm en el segmento anterior del LSD no visible en estudio previo. No se observa linfonodos mediastínicos aumentados de tamaño. Corazón de tamaño normal.

Impresión diagnóstica:
Pequeños nódulos pulmonares de naturaleza indeterminada, sin cambios. Pequeño nódulo de 2 mm de aparición reciente en el segmento anterior del LSD